Informe de TC de tórax

Hallazgos:
Se obtiene adecuado contraste de la arteria pulmonar y sus ramas. Tronco de la arteria pulmonar de calibre normal, mide hasta 2.4 cm. No se observan defectos de llenado sugerentes de trombo. Corazón de tamaño normal. Relación ventrículo derecho / ventrículo izquierdo menor a 1. Árbol traqueo bronquial principal permeable. No se observan signos de neumotórax. Derrame pleural mayor a derecha, asociado a atelectasia pasiva basal derecha. Áreas en vidrio esmerilado en la base izquierda que podrían corresponder a fenómenos hipoventilatorios. Se observan algunas bulas subpleurales en la base izquierda. No se observan linfonodos aumentados de tamaño. Nodulo tiroideo izquierdo.

Impresión:
Examen negativo para TEP. Derrame pleural bilateral, de moderada cuantía a derecha.